TC de tórax
Descripción de hallazgos: Tráquea y bronquios principales permeables de calibre conservado. En el parénquima pulmonar persisten las opacidades de aspecto reticular periférico en ambos pulmones, visible en estudio anterior, sin variaciones significativas y que son compatibles con una enfermedad pulmonar intersticial difusa. No se observan evidencias de panalización, focos de condensación ni nódulos. Leve dilatación bronquial cilíndrica en segmentos posteriores de ambos lóbulos inferiores. Grandes vasos de configuración y calibre normal. Ateromatosis aórtica. Corazón aumentado de tamaño. Linfonodos mediastínicos e hiliares de tamaño normal.
Impresión: Signos de enfermedad pulmonar intersticial difusa, sin características de UIP, y sin cambios al comparar con estudio previo. Podría corresponder a una neumonia intersticial no específica. Cardiomegalia. Ateromatosis aórtica.